TC de tórax
Hallazgos: Vía aérea principal permeable. No se observa focos de condensación ni nódulos pulmonares mayores de 5 mm. No se observa derrame pleural. Superficie pleural lisa. Grandes vasos mediastínicos permeables y de calibre normal. Corazón de tamaño normal, no se observa derrame pericárdico. Linfonodo retrocrural derecho de 8 mm. No se observa otros linfonodos mediastínicos o hiliares aumentados de tamaño. Algunos linfonodos cervicales inferiores izquierdos de hasta 13 mm. Esqueleto torácico sin lesiones infiltrativas. Pequeña hernia hiatal y cambios quirúrgicos de gastrectomía parcial.
Impresión: Adenopatías cervicales inferiores izquierdas y retrocrural derecha. Pequeña hernia hiatal.